INFORME DE TC DE TÓRAX
HALLAZGOS: El examen muestra un aumento de volumen paratraqueal derecho, de densidad hemática, parcialmente evaluable en este estudio sin contraste. Aparentemente se extiende desde la confluencia yugulo subclavia hasta la altura del bronquio fuente derecho, midiendo 6 x 2 x 3cm aproximadamente, compatible con un hematoma. Éste desplaza levemente la tráquea hacia contralateral, sin comprimirla. Aumento de volumen cervical lateral derecho en relación al punto de entrada del catéter con edema del tejido circundante y del tejido adiposo mediastínico en relación al trayecto del catéter. El extremo del catéter se encuentra fuera del lumen de la vena cava, lateral al extremo distal de la tráquea, con algunas burbujas de gas adyacentes. No se observa derrame pericárdico. Derrame pleural laminar bilateral. Árbol traqueo-bronquial principal permeable. Fenómenos atelectásicos hipoventilatorios en ambas bases pulmonares. No se observan condensaciones ni nódulos. Corazón de tamaño normal. Grandes vasos mediastínicos de trayecto y calibre normales. No se observan linfonodos mediastínicos aumentados de tamaño.
IMPRESIÓN: Hematoma cervical lateral derecho y hematoma mediastínico derecho en relación al trayecto del catéter venoso central, el cual se encuentra fuera del lumen de la cava superior.